HALLAZGOS:
Árbol tráqueo-bronquial principal permeable. Traqueocele posterolateral derecho de 10mm. Grandes vasos mediastínicos de trayecto y calibre normal. Pulmones bien insuflados. Imágenes cicatriciales hacia ambos vértices pulmonares. En el segmento basal posterior del lobulo inferior derecho se observa masa ovalada de centro hipodenso, que no realza tras la administración de contraste, que mide 40 x 25 mm de diámetro mayor, con algunos tractos densos hacia el parénquima adyacente. No se observa derrame pleural. No se observa linfonodos mediastínicos aumentados de tamaño. Corazón de tamaño normal.

IMPRESIÓN DIAGNÓSTICA:
Masa pulmonar del lóbulo inferior derecho de aspecto quístico.